TOMOGRAFÍA COMPUTADA DE TÓRAX

HALLAZGOS:
Tráquea y bronquios principales permeables. Nódulo sólido menor de 3 mm del segmento basal anteromedial del lóbulo inferior izquierdo. No se observan focos de condensación ni nódulos pulmonares sospechosos. Superficies pleurales sin alteraciones. Corazón de tamaño normal. Pericardio fino. Grandes vasos mediastínicos de calibre y trayecto normal. No se observan linfonodos aumentado de tamaño. Esqueleto torácico sin lesiones óseas destructivas. Foco esclerótico del cuerpo vertebral de T9.

IMPRESIÓN DIAGNÓSTICA:
Estudio sin hallazgos significativos.